TC de tórax

Hallazgos:
Tráquea y bronquios principales permeables. Moderado enfisema pulmonar de distribución preferente de centrolobulillar y predominio en lóbulos superiores. Múltiples focos relativamente bien delimitados de aumento de la densidad en vidrio esmerilado, asociados a engrosamiento de los septos y retículo intralobulillar, distribuidos en parche, con predominio en el lóbulo superior derecho, pero también pequeños foco en lóbulo superior izquierdo e inferior izquierdo. Escasa opacidad reticular en corteza del lóbulo inferior. Corazón de tamaño normal, con escasa calcificación del arco aórtico. Ganglios en la región subcarinal y paratraqueal inferior levemente aumentados de tamaño hasta 10 mm, no confluentes, probablemente reactivos.

Impresión:
Las alteraciones de relleno alveolar parcheado descritas probablemente sean de origen infeccioso, se sugiere controlar. Moderado enfisema. Adenopatías mediastínicas probablemente reactivas.